Tomografía computada de tórax
Hallazgos: Árbol tráqueo bronquial permeable, con tubo endotraqueal a 2 cm de la carina. Grandes vasos mediastínicos en adecuada ubicación. Tronco de la arteria pulmonar de calibre de hasta 36 mm. Condensaciones multifocales, asociada a áreas de vidrio esmerilado de predominio bi basal, asociado a moderado derrame pleural. Bulas subpleurales del segmento apical y anterior del lóbulo superior derecho y bi basal, la mayor de 2,5 cm. Catéter venoso central con extremo en aurícula derecha. Corazón de tamaño normal. Linfonodos aumentados de tamaño para traqueales y paraorticos de hasta 12 mm
Impresión diagnóstica: Focos de condensación multifocales asociado a áreas de vidrio esmerilado, que puede estar en contexto de hemorragia alveolar. Moderado derrame pleural bilateral. Linfonodos mediastinicos aumentados de tamaño de aspecto inespecifico. Bulas subpleurales.